Tomografía computada de tórax

Descripción de hallazgos:
Arbol tráqueo-bronquial principal permeable. No se observan imágenes de condensación ni nódulos mayores a 4 mm. Bandas atelectásicas subsegmentarias bibasales y lingulares. Superficies pleurales y pericardio sin alteraciones. Corazón de tamaño normal. Grandes vasos mediastínicos de calibre y trayecto conservado. Origen común de arteria carótida común izquierda desde el tronco braquiocefálico como variante anatómica. No se observan linfonodos mediastínicos aumentados de tamaño. Fracturas por aplastamiento de cuerpos vertebrales dorsales 6° y 7°, sin variación. Fracturas de aspecto antiguo de arcos costales póstero-laterales del 5° al 8° arcos costales derechos, fracturas de arcos costales izquierdos del 3° al 10° con placas y tornillos de osteosíntesis en 7° y 8° arcos costales izquierdos, sin variación. Fractura consolidada de clavícula derecha, sin cambios. Pequeña imagen hipodensa hepática de aspecto quístico Pequeños cálculos renales bilaterales de hasta 3 mm a izquierda, no obstructivos.

Impresión:
Nefrolitiasis bilateral no obstructiva.